Tomografía computada de tórax
Hallazgos: Arbol traqueo bronquial principal permeable. Bronquiectasias cilíndricas en el lóbulo inferior derecho con impactación mucosa de algunos bronquios subsegmentarios. Finas bandas atelectásicas en el lóbulo inferior izquierdo. Pequeñas densidades focales reticulares en el lóbulo superior derecho inespecificas, que pueden guardar relación con un cuadro inflamatorio . Escasas imágenes de enfisema centro lobulillar. No se observa nódulos o masas pulmonares. Abundantes placas calcificadas en las paredes aórticas. Cámaras cardiacas de tamaño normal. Calcificaciones en el plano de la válvula aórtica. Abundantes calcificaciones en arterias coronarias. Discreta dilatación del esófago con contenido en su interior. No se observa linfonodos mediastínicos aumentados de tamaño. Aplastamiento de la cuarta, octava y undécima vértebra dorsal.